TC DE TÓRAX
HALLAZGOS: Árbol tráqueo-bronquial principal permeable. Tubo endotraqueal con extremo distal a 2,4cm de la carina. La aorta ascendente mide 29 mm y la descendente 27 mm. El tronco de la arteria pulmonar mide 30 mm. Imagen de partes blandas en relación de los troncos supra-aórticos que se extiende principalmente por las carótidas, particularmente la común derecha sin disminuir el lúmen. Sin contraste es espontáneamente hiperdenso. Catéter venos central que ingresa por vena subclavia izquierda y presenta su extremo distal en vena cava superior. Pulmones presentan múltiples áreas parcheadas bilaterales en vidrio esmerilado, con leve predominio de los segmentos basales posteriores. Derrame pleural leve bilateral mayor a derecha. No se observa linfonodos mediastínicos aumentados de tamaño. Corazón de tamaño normal. Sonda enteral, con extremo distal en estómago.
IMPRESIÓN: Los hallazgos descritos son concordantes con la sospecha de una hemorragia alveolar. Leve derrame pleural bilateral mayor a derecha. La imagen de partes blandas que rodea los vasos supra-aórticos corresponde a un sangramiento local o manifestación de vasculitis. Ateromatosis aórtica.